INFORME DE TC DE TÓRAX

HALLAZGOS:
Árbol tráqueo-bronquial principal permeable. Ha disminuido el compromiso pulmonar al comparar con estudio anterior, tanto de la extensa condensación del LSI como también los focos de condensación nodulares del lado derecho. No se han agregado nuevos focos. Han disminuido los signos de edema intersticial en el lóbulo superior izquierdo. Leve derrame pleural izquierdo, de menor magnitud que en estudio anterior. Derrame laminar a derecha. Grandes vasos y corazón sin cambios. No se observa linfonodos mediastínicos aumentados de tamaño.